INFORME DE TC DE TÓRAX

HALLAZGOS:
Examen técnicamente adecuado, con buena opacificación de la arteria pulmonar y sus ramas. No se observan defectos de llene en el árbol arterial pulmonar compatibles con trombos. Tronco de la arteria pulmonar mide 31 mm de diámetro. Cámaras cardiacas de tamaño conservado, con relación VD/VI < 1. Grandes vasos mediastínicos de trayecto normal. Aorta de calibre normal, con placas de ateroma parcialmente calcificadas sin cambios. Catéter venoso central yugular interno derecho con extremo distal en vena cava superior, sin identificarse trombos en su trayecto. No se observan linfonodos mediastínicos aumentados de tamaño. Ha aumentado el derrame pleural bilateral leve, actualmente mayor a izquierda. Leve derrame pericárdico. Árbol traqueo-bronquial principal permeable. Traqueostomía bien situada con algunas secreciones luminales. Atelectasia completa del LII y de gran parte del LID. Atelectasias subsegmentarias en ambos lóbulos superiores. No se identifican imágenes de condensación. Esqueleto torácico sin lesiones traumáticas ni infiltrativas evidentes.

IMPRESIÓN DIAGNÓSTICA:
Examen sin evidencias de tromboembolismo pulmonar. Atelectasias bilaterales según lo descrito. Derrame pleural bilateral de leve cuantía, mayor en relación a estudio previo. Dilatación del tronco de la arteria pulmonar que puede estar en contexto de hipertensión pulmonar. Ateromatosis aórtica.